Hallazgos: Árbol tráqueo-bronquial principal permeable, con discreto engrosamiento de los bronquios principales. No se observa imágenes de condensación. Nódulo sólido, de contornos bien definidos, que mide 12 mm de diámetro mayor, en el segmento basal posterior del lóbulo inferior derecho (imagen 166 serie uno). Nódulo de 4 mm en el segmento basal lateral del lóbulo inferior izquierdo (imagen 237). Superficies pleurales y pericardio sin alteraciones. No se observa derrame. Corazón de tamaño normal. Grandes vasos mediastínicos de trayecto y calibre normal. El tronco de la arteria pulmonar mide 26 mm. Ateromatosis calcificada aorto-coronaria. Calcificaciones de la válvula aórtica. No se observa linfonodos mayores de 10 mm. Linfonodos calcificados en el hilio derecho. No se observa lesiones óseas destructivas.
Impresión: Nódulos pulmonares bilaterales, de naturaleza indeterminada. Ateromatosis calcificada aorto-coronaria.